Tomografía computada de tórax

Descripción de hallazgos:
Corazón aumentado de tamaño a expensas principalmente de la aurícula izquierda. Calcificaciones en relación a la válvula mitral. Aterosclerosis aortica y coronaria. En el parénquima pulmonar destaca la presencia de focos de relleno alveolar pequeños en el segmento superior, lateral y posterior del LII asociado a nódulos centrolobulillares basales bilaterales con aspecto de compromiso infeccioso. Árbol tráqueo-bronquial principal permeable. Grandes vasos mediastínicos de trayecto y calibre normal. La arteria pulmonar principal mide 28 mm. Vía venosa con extremo en vena cava superior. Leve derrame pleural izquierdo laminar Se observa linfonodos aumentados de tamaño en el mediastino posterior adyacente a la aorta descendente, el esófago y retrocrurales. Los linfonodos del mediastino medio son prominentes de hasta 10 mm. Adenopatías mesentéricas.

Impresión:
Hallazgos concordantes con estenosis mitral. Signos sugerentes de compromiso inflamatorio-infeccioso pulmonar en los lóbulos inferiores. Adenopatías mediastinicas y abdominales. Aterosclerosis aortica y coronaria.